TC de tórax

Hallazgos:
Tráquea y bronquios principales permeables. Compromiso pulmonar intersticial caracterizado por retículo y opacidades en vidrio esmerilado bilaterales con claro predominio basal donde muestra distribución predominante peribronquial y en menor medida subpleural, identificando algunas áreas de respeto. Asocia bronquiolectasias y bronquiectasias por tracción significativamente mayores en ambos lóbulos inferiores. En lóbulos superiores el retículo y engrosamiento septal, así como las opacidades en vidrio esmerilado y algunas imágenes de relleno alveolar muestran distribución subpleural. No observo panalización. Pequeño foco nodular de relleno alveolar pericisural en el segmento posterior del lóbulo superior derecho. No identifico nódulos de aspecto sospechoso. Grandes vasos mediastínicos de calibre conservado. Tronco de la arteria pulmonar mide 17 mm. Corazón de tamaño normal. Pericardio fino, sin derrame. No observo derrame pleural. Aorta torácica de calibre conservado, con pequeña placa calcificada en el arco y en segmentos visibles de la aorta abdominal Linfonodos mediastínicos menores de 10 mm en sus ejes menores. Alteración difusa de la densidad ósea con algunas imágenes focales hipodensas en cuerpos vertebrales torácicos (p.ej. T1, T2, T3 y T9 ), esternón y escápula derecha, no caracterizables por este método. Cambios degenerativos en articulaciones costo-transversas.. Leve dilatación esofágica.

Impresión:
Enfermedad pulmonar intersticial difusa con patrón tipo NSIP fibrosa, hallazgo a considerar en contexto colagenopatía. Las imágenes de relleno alveolar podrían corresponder a focos de neumonía organizada. Mínima ateromatosis aórtica. Leve dilatación esofágica. Alteración difusa de la densidad ósea, con algunas pequeñas imágenes hipodensas en esqueleto torácico, de naturaleza indeterminada. Puede ser mejor caracterizado con RM de estimarse necesario